TC de tórax

Hallazgos:
Árbol traqueo-bronquial principal permeable. Pulmones adecuadamente insuflados, sin imágenes de condensación ni nódulos. Algunas finas bandas atelectásicas subsegmentarias en ambos lóbulos inferiores. Pequeña área de enfisema centrolobulillar en el LSI. Superficies pleurales y pericardio sin alteraciones. Corazón de tamaño normal. Grandes vasos mediastínicos de trayecto y calibre normales No se observan linfonodos mediastínicos aumentados de tamaño. Esqueleto torácico sin lesiones. Reservorio de quimioterapia en pared torácica izquierda con su extremo distal en vena cava superior.

Impresión:
Examen sin evidencia de diseminación intratorácica. Finas bandas atelectásicas bibasales.